Tomografía computada de tórax

Hallazgos:
Árbol traqueo-bronquial principal permeable. A la altura del cuerpo vertebral C6, la tráquea se encuentra improntada en su aspecto posterior por una lesión nodular de aproximadadamente 11 mm de diámetro, en contacto con la pared anterior del esófago, sin un plano de clivaje evidente entre ellos. Ascenso del hemidiafragmático izquierdo, asociado a atelectasias subsegmentarias basales ipsilaterales, sin cambios. No se observan imágenes de condensación ni nódulos sospechosos. Algunos pequeños nódulos calcificados bilaterales, el mayor de 4 mm en el segmento posterior del lóbulo superior derecho, sin cambios respecto a estudio previo, benignos. No se observa derrame pleural ni pericárdico. Corazón de tamaño normal. Calcificaciones del plano valvular mitral y de vasos coronarios. Grandes vasos mediastínicos de trayecto y calibre normales. Ateromatosis cálcica aórtica y de vasos supraaórticos. No se observan linfonodos mediastínicos ni hiliares aumentados de tamaño. Esqueleto torácico sin lesiones de aspecto agresivo. Hemangioma en el cuerpo vertebral T2, sin cambios. Espondilosis dorsal. Quiste hepático izquierdo de aspecto simple, de 9 mm, sin cambios.

Impresión:
Nódulo retrotraqueal, de posible origen secundario. Ascenso del hemidiafragmático izquierdo, sin cambios. Ateromatosis aortocoronaria y de vasos supraaórticos. Espondilosis dorsal.